TC DE TÓRAX

HALLAZGOS:
Árbol traqueo bronquial permeable. No observo focos de consolidación. Bandas cicatriciales apicales bilaterales, mayor a derecha, con algunas calcificaciones en su espesor sugerentes de secuelas de tuberculosis. Múltiples nódulos pulmonares calcificados derechos, el mayor de ellos en el segmento basal anterior de 10 mm (imagen 202). Engrosamiento intersticial intralobulillar subpleural, de predominio basal posterior, bilateral, asociado a bronquiolectasias por tracción e incipiente panal hacia las bases. No observo derrame pleural. Corazón de tamaño normal. Mínimo derrame pericárdico. Se observan algunos linfonodos mediastínicos calcificados. Placas de ateroma calcificadas aórticas y de arterias coronarias. Esqueleto torácico sin lesiones óseas traumáticas ni destructivas evidentes.

IMPRESIÓN:
Enfermedad pulmonar intersticial con elementos de fibrosis (consistente con UIP) Cicatrices apicales bilaterales. Ateromatosis aórtica y de arterias coronarias.